Tomografía computada de tórax

Hallazgos:
Árbol traqueo-bronquial principal permeable. Pulmones adecuadamente insuflados, no se observa imágenes de condensación. Nódulo calcificado de 3 mm en segmento anterior del LSD (imagen 121), benigno. Nódulo en vidrio esmerilado de 5 mm en segmento lateral del LM (imagen 175). Nódulos sólidos de 7 mm en segmento anterior (imagen 104) del LSI, de 10 mm en segmento lingular (imagen 150) y 2 nódulos sólidos de 7 y 10 mm en LII (imagen 199 y 242 respectivamente), de distribución al azar. Nódulo subpleural en el lóbulo medio de 7 mm (imagen 189). Finas opacidades reticulares subpleurales pulmonares bilaterales en los lóbulos inferiores, con tenue vidrio esmerilado y escasas bronquiolectasias por tracción. No se observa panal. Superficies pleurales y pericardio sin alteraciones. Corazón de tamaño normal. Grandes vasos mediastínicos de trayecto y calibre normales. No se observa adenopatías mediastínicas. Esqueleto torácico sin lesiones destructivas.

Impresión:
Nódulos pulmonares sugerentes de implantes secundarios. Signos de enfermedad pulmonar intersticial leve, con algunos elementos de fibrosis.